TC DE TÓRAX
HALLAZGOS: Se obtuvo adecuada representación de la arteria pulmonar y sus ramas. Se identifica un defecto de llenado compatible con trombo en ramas sub segmentarias de ambos lobulos inferiores y lobulo medio. La relación ventrículo derecho - izquierdo es menor a 1. El calibre de la arteria pulmonar es de 19 mm. Corazón de tamaño normal. No se identifica derrame pericárdico. Discreta dilatación de la porción ascendente de la aorta, que alcanza 4,4 cm. Linfonodos mediastínicos de tamaño conservado. No se observa focos de condensación en ambos campos pulmonares. No se identifica derrame pleural.
IMPRESIÓN: Hallazgos compatibles con tromboembolismo pulmonar sub segmentario, sin signos de sobrecarga vetricular derecha. Dilatación de la aorta ascendente.